Tomografía computada de tórax

Hallazgos:
Árbol traqueo-bronquial principal permeable. No se identifica imágenes de condensación ni nódulos. Superficies pleurales y pericardio sin alteraciones. Corazón de tamaño normal. Grandes vasos mediastínicos de trayecto y calibre normales. No se observan linfonodos mediastínicos aumentados de tamaño. Esqueleto torácico sin lesiones traumáticas ni infiltrativas evidentes. Dilatación y contenido líquido del esófago torácico, con un engrosamiento parietal de la unión esófago-gástrica. A este nivel, se reconoce una imagen nodular endoluminal sólida de bordes bien definidos, con pequeñas áreas con densidad de tejido adiposo en su espesor. Mide 19 x 20 x 28 mm en sus ejes mayores, sin evidente compromiso transmural. En los segmentos abdominales visibles se identifica una lesión focal hepática de aspecto quística de 12 mm ubicada segmento VI y un cálculo vesicular parcialmente calcificado de 8 mm. Divertículos de colon, sin signos de complicación.

Impresión:
Engrosamiento parietal de la unión esófago-gástrica, con una imagen nodular endoluminal con áreas de tejido adiposo, hallazgo que se sugiere evaluar en forma dirigida con estudio endoscópico. Lesión focal hepática de aspecto quístico. Colelitiasis. Divertículos de colon, sin signos de complicación.